Tomografía computada de tórax

Descripción de hallazgos:
Árbol traqueo-bronquial principal permeable. Engrosamiento de las paredes bronquiales. Secuela de tuberculosis caracterizada por cavitaciones y densidades en banda de aspecto residual en ambos ápices pulmonares. Disminución del volumen pulmonar izquierdo acompañado de bronquiectasias bilaterales, mayores a izquierda, algunas quísticas. Estas se acompañan de fenómenos de impactación mucosa bilateral. En particular en los segmentos basales derechos se observan tapones mucosos de alta densidad (hasta 115 UH), asociados a nódulos centrolobulillares, la mayoría de ellos con distribución en “árbol en brote”. Escasa cantidad de contenido en la cavidad superior izquierda descrita previamente. La cavidad residual apical derecha está ocupada parcialmente por conteido y se ha agregado engrosamiento pleural adyacente No se observa derrame pleural. Engrosamiento pleural bilateral superior, mayor a izquierda, sin cambios respecto a examen previo. Corazón de tamaño normal. Pericardio sin alteraciones. Grandes vasos mediastínicos de trayecto y calibre conservado. Ateromatosis calcificada de aorta y sus ramas supraaórticas y coronarias. No se observan linfonodos mediastínicos aumentados de tamaño. Esqueleto torácico sin alteraciones. Glándula tiroides de aspecto heterogéneo, con nódulos en forma bilateral, sin cambios respecto a examen previo.

Impresión:
Secuelas de TBC. Bronquiectasias bilaterales, mayor a izquierda. Impactación mucosa de la vía aérea. Ocupación parcial de cavidad residual apical derecha y cambios inflamatorios que puede corresponder a un aspergiloma. Disminución del contenido en la cavidad residual apical izquierda visible en estudio previo. Ateromatosis calcificada aortocoronaria. Nódulos tiroideos sin cambios respecto a examen previo.